Hallazgos:
Examen limitado por artefacto de movimiento. Traque y bronquios principales permeables. Tubo endotraqueal próximo a la carina. Condensación y atelectasia de segmentos basales posteriores de ambos lóbulos inferiores No se identifican nódulos pulmonares mayores de 4mm. Superficie pleural y pericardio sin alteraciones. Cardiomegalia difusa. Aorta elongada con lateralización a derecha de su porción descendente proximal y placas ateromatosas calcificadas parietales aórticas, coronarias y de troncos supraaórticos. No se observan linfonodos mediastínicos aumentados de tamaño. Esqueleto torácico sin lesiones de aspecto agresivo. Hernia hiatal con contenido adiposo y ascenso de fondo gástrico.

Impresión:
Condensaciones atelectásicas bibasales. Cardiomegalia. Ateromatosis aortocoronaria. Hernia hiatal.